Descripción de hallazgos:
Examen técnicamente adecuado, con buena opacificación de la arteria pulmonar y sus ramas. No se observan defectos de llene en el árbol arterial pulmonar compatibles con trombos. Tronco de la arteria pulmonar de 26 mm de diámetro. Cámaras cardiacas de tamaño conservado, con relación VD/VI < 1. Grandes vasos mediastínicos sin alteraciones. Placas calcificadas aórticas. Como variante anatómica de observa la arteria vertebral izquierda con origen en arco aórtico. No se observan linfonodos mediastínicos aumentados de tamaño. Superficies pleurales y pericardio sin alteraciones. Árbol traqueo-bronquial principal permeable. Opacidades en vidrio esmerilado y escasos nódulos centrolobulillares, algunos de los cuales presentan patrón de árbol en brote en los segmentos basales de ambos lóbulos inferiores con predominio a derecha. Imagen de condensación con broncrograma aéreo en el segmento superior del LID. Bandas atelectásicas bibasales. Médula ósea con densidad heterogénea en forma difusa.

Impresión:
Examen sin evidencias de tromboembolismo pulmonar actual. Condensación del segmento superior del LID, opacidades en vidrio esmerilado y nódulos centrolobulillares con patrón de árbol en brote bibasales, que pueden estar en el contexto de un proceso inflamatorio-infeccioso. Ateromatosis aórtica. Médula ósea con densidad heterogénea en forma difusa, hallazgo de naturaleza indeterminada.